Hallazgos:
Aorta torácica de trayecto conservado, presenta placas de ateroma calcificadas en la válvula aórtica y en la raíz aórtica y otras extensas de aspecto mixto en su porción ascendente y descendente, con signos de ulceración en ese último nivel. Presenta dilatación fusiforme en su porción ascendente de 41 mm. No hay evidencia de disección ni hematomas intramurales agudos. Se observa además, calcificaciones de arterias coronarias y un aneurisma parcialmente trombosado, de 17 mm, en el origen del tronco braquicefálico Medidas de la aorta: Segmento Medida (mm) Anillo valvular aórtico 20 Porción sinusal 32 Unión sino-tubular 26 Aorta ascendente proximal 33 a 41 Aorta ascendente distal 36 Arco aórtico transverso 27 Aorta descendente 27 Tronco de la arteria pulmonar de 24 mm de diámetro, sin imágenes luminales sugerentes de trombos. Corazón de tamaño normal. Linfonodos mediastínicos e hiliares de tamaño normal. Leve derrame pleural izquierdo con componente cisural. No se observa derrame pericárdico. Árbol traqueo-bronquial principal permeable. Pulmones adecuadamente insuflados, sin imágenes de condensación. Esqueleto torácico sin lesiones. Quiste renal izquierdo de aspecto simple de 27 mm.

Impresión:
Extensa ateromatosis mixta de la aorta torácica, con dilatación fusiforme en su porción ascendente y signos de ulceración en la descendente. Aneurisma parcialemente trombosado en el tronco braquiocefálico. Ateromatosis coronaria. Derrame pleural izquierdo.